TC de tórax
Hallazgos: Árbol traqueobronquial principal permeable. Opacidades en vidrio esmerilado de distribución parcheada y predominio subpleural, en ambos lóbulos superiores e inferiores, mayores a derecha, asociados a pequeño foco de condensación en el segmento superior del LID. Pequeños nódulos con distribución en árbol en brote en el lóbulo medio e inferior derecho. Bandas atelectásicas y leve condensación bibasales. No se observa derrame pleural ni neumotórax. Corazón de tamaño normal. No se observa derrame pericárdico. Grandes vasos mediastínicos de calibre normal. El tronco de la arteria pulmonar mide 26 mm. Algunos linfonodos paratraqueales inferiores derechos, subcarinales y prevasculares de hasta 8 mm. No se observan lesiones óseas de aspecto agresivo.
Impresión: Opacidades en vidrio esmerilado y de condensación bilaterales concordantes con neumonía viral.